Informe de TC de tórax

Descripción de hallazgos:
Árbol tráqueo-bronquial principal permeable. Pulmones bien insuflados, sin imágenes de condensación ni nódulos mayores de 4 mm. Las áreas de atenuación en vidrio esmerilado en relación al pulmón derecho, permanecen sin variaciones respecto a estudio previo. No se observa derrame pleural. No se observa linfonodos mediastínicos aumentados de tamaño. Grandes vasos mediastínicos de trayecto y calibre normal, permeables. Corazón de tamaño normal.

Impresión:
Control de Ca testicular, con opacidades en vidrio esmerilado, sin cambios respecto a examen anterior.